INFORME DE TC DE TÓRAX
HALLAZGOS: Árbol traqueo-bronquial principal permeable. Impactaciones mucosas de la vía aérea distal. No se observa imágenes de condensación ni nódulos de carácter sospechoso. Trazas de enfisema centroacinar. Retracciones pleurales apicales bilaterales, mayores a derecha, estables. Pericardio sin alteraciones. Corazón de tamaño normal. Grandes vasos mediastínicos de trayecto y calibre normales. Leve dilatación sacular asociada a calcificaciones en el arco aórtico y en la aorta descendente, sin cambios respecto de estudios previos. No se observan linfonodos mediastínicos aumentados de tamaño. En la axila izquierda se identifica una adenopatía de forma redondeada, de 11 mm en su eje menor, no presente en estudios previos. Esqueleto torácico sin lesiones destructivas evidentes. Reservorio de quimioterapia en la región pectoral derecha, con extremo distal en aurícula derecha.
IMPRESIÓN: Adenopatía axilar izquierda, no presente en estudio previo. Resto del estudio sin cambios.